Tomografía computada de tórax

Descripción de hallazgos:
Vía aérea principal permeable. Los nódulos y opacidades nodulares visibles en estudio anterior permanecen sin cambios significativos. Ha aparecido un nódulo sólido de 6 mm apical izquierdo y otro pequeño nódulo de 4 mm en segmento anterior del lóbulo inferior derecho. No se observa derrame pleural ni neumotórax. Corazón de tamaño conservado, con calcificaciones en plano valvular aórtico. Derrame pericárdico laminar, de similar cuantía que en examen previo. Placas de ateroma parcialmente calcificadas en aorta y arterias coronarias. Leve dilatación de aorta ascendente. Adenopatía subcarinal sin cambios, mide 2.3 cm. Imagen quistica adyacente al lóbulo tiroideo izquierdo, sin variaciones. No se observan lesiones óseas destructivas.

Impresión:
Aparición de dos nódulos pulmonares, uno en el lóbulo superior izquierdo y otro en el lóbulo inferior derecho. Resto de los nódulos sin cambios significativos. Adenopatía subcarinal sin cambios. Derrame pericárdico laminar.